Tomografía computada de tórax

Hallazgos:
Árbol traqueo-bronquial principal permeable. Pulmones adecuadamente insuflados. Se observan múltiples pequeños nódulos centrolobulillares en vidrio esmerilado, de predominio apical bilateral. No se observa nódulos de estas características mayores de 5 mm de diámetro. Superficies pleurales y pericardio sin alteraciones. Corazón de tamaño normal. Grandes vasos mediastínicos de trayecto y calibre normales. No se observan linfonodos mediastínicos aumentados de tamaño. Esqueleto torácico sin lesiones. Incidentalmente se aprecia nódulo de 14 mm hipodenso en la glandula suprarrenal izquierda, que impresiona corresponder a un adenoma.

Impresión diagnóstica:
Los hallazgos descritos en el parénquima pulmonar, son compatibles con una bronquiolitis respiratoria secundaria al tabaco. Nódulo suprarrenal izquierdo, que impresiona corresponder a un adenoma. Se sugiere evaluar en forma dirigida.